INFORME DE TC DE TÓRAX
HALLAZGOS: Árbol traqueo-bronquial principal permeable. Pulmones sin imágenes de condensación. Nódulo de 4 mm en el segmento basal lateral del LII (imagen 147), sin cambios. Superficies pleurales y pericardio sin alteraciones. Corazón de tamaño normal. Grandes vasos mediastínicos de trayecto y calibre normales. No se observan linfonodos mediastínicos aumentados de tamaño. Esqueleto torácico sin lesiones óseas traumáticas ni infiltrativas. Incurvación escoliótica de convexidad izquierda. Hernias diafragmáticas posteriores con contenido adiposo.
IMPRESIÓN DIAGNÓSTICA: Pequeño nódulo pulmonar izquierdo de naturaleza indeterminada, sin cambios.